DESCRIPCIÓN DE HALLAZGOS: Vía aérea traqueo bronqueal permeable. Istmo tiroideo prominente. Ascenso de hemidiafragma derecho y atelectasia pasiva adyacente. No se observan focos de condensación. Pequeños nódulos pulmonares sin cambios al comparar con estudio previo. Tampoco se observan cambios en las opacidades subpleurales, la más evidente en el LII. Corazón de tamaño normal. Grandes vasos torácicos y mediastínicos de calibre y trayectos normales. El tronco de la arteria pulmonar mide 27 mm y la aorta ascendente mide 36 mm. En el territorio vascular pulmonar se observan arterias con lumen de baja densidad que podrían corresponder a trombos. La evaluación es sólo parcial debido a artefactos de movimiento. No se observan adenopatías mediastínicas mayores a 10 mm. Cambios degenerativos de segmentos de columna torácica. Pequeño foco de esclerosis de columna dorsal que no era evidente previamente.
IMPRESIÓN DIAGNÓSTICA: Nódulos pulmonares estables. Hallazgos sospechosos de TEP.